Antecedentes:
Control de nódulos pulmonares. Se compara con tomografías previas hasta el año 1015.

Hallazgos:
Tráquea y bronquios permeables. Los pequeños nódulos pulmonares visualizados en tomografías previas no presentan variaciones. Persisten las opacidades nodulares centrolobulillares que se observan especialmente en el año 2018, algunas de las cuales tienen leve mayor tamaño p.ej. uno de ellos ubicado en el segmento basal lateral derecho que medía 6 mm, mide 8 mm (imagen 189) y otro nódulo más inferior de 7 mm no presenta cambios. No se observan focos de condensación o derrame pleural. Corazón y grandes vasos de tamaño normal. Linfonodos hiliares y mediastínicos sin alteraciones. Estructura ósea sin lesiones destructivas o infiltrativas.

Impresión:
Pequeño nódulos pulmonares sin cambios los controles. Opacidades centrolobulillares bibasales persistentes, sugerentes de enfermedad de la vía aérea distal.